Tomografía computada de tórax

Descripción de hallazgos:
Árbol traqueo-bronquial principal permeable. Pulmones sin imágenes de condensación ni nódulos mayores de 4 mm. Pequeño nódulo pulmonar de 4 mm el segmento apicoposterior del LSI (im 43). Superficies pleurales y pericardio sin alteraciones. Corazón de tamaño normal. Grandes vasos mediastínicos de calibre normales. Hipoplasia de arteria vertebral derecha. Adenopatías mediastínicas subcarinales de hasta 17 mm en su eje menor, no evidentes en examen previo. Linfonodos periesofágicos y paracardiaco derecho de 6 mm en sus diámetros menores, sin cambios. Engrosamiento parietal concéntrico del esófago distal-unión gastro esofágica, que se extiende a través de la curvatura menor hasta el cuerpo gástrico. Esqueleto torácico sin lesiones traumáticas ni infiltrativas evidentes.

Impresión diagnóstica:
Engrosamiento parietal neoplásico de esófago distal y gástrico. Adenopatías subcarinales, no visibles en TC previa. INFORME PACIENTE PROTOCOLO SEGÚN RECIST V 1.1 LESIONES TARGET No hay. LESIONES NO TARGET Sitio Subsitio Pulmón LSI Apicoposterior Presente (estable) LESIONES NUEVAS Nº Órgano Subsitio Medidas (mm) 1 Mediastino Subcarinal 17